TOMOGRAFÍA COMPUTADA DE TÓRAX

HALLAZGOS:
Vía aérea principal permeable. No se observa focos de condensación ni nódulos pulmonares sospechosos. Pequeño nódulo de 3 mm en el segmento basal anteromedial del lóbulo inferior derecho. Atelectasias subsegmentarias bibasales. No se observa derrame pleural. Grandes vasos mediastínicos de calibre conservado. Extensas calcificaciones en el plano valvular aórtico. Fina calcificación en la región sinusal de la raíz aórtica. No se observa placas calcificadas en la aorta ascendente tubular. Corazón de tamaño conservado. Linfonodos mediastínicos menores de 10 mm. Imágenes hiperdensas en el seno renal derecho, que pueden ser de origen vascular.

IMPRESIÓN:
Signos de valvulopatía aórtica.